TC de tórax
Hallazgos: Adecuada opacificación de la arteria pulmonar y sus ramas. No se identifican defectos de llenado que sugieran trombos. Tronco de la arteria pulmonar de calibre normal. Relación VD / VI menor de 1. Restantes grandes vasos del mediastino de calibre normal. Corazón de tamaño normal. No se observan adenopatías mediastínicas. Vía aérea principal permeable. Opacidad lingular sin cambios significativos. Nódulo de 5 mm en segmento posterior del lóbulo superior derecho (imagen 135). No se observa derrame pleural ni pericárdico.
Impresión: Examen sin evidencias de tromboembolismo pulmonar. Nódulo pulmonar derecho de naturaleza indeterminada.